TC de tórax

Descripción de hallazgos:
Árbol traqueobronquial principal con algunas secreciones endoluminales alrededor de la cánula endotraqueal, la cual se encuentra bien posicionada. Cambios cicatriciales pleuropulmonares en el segmento anterior del lóbulo superior derecho. Disminución significativa de tamaño y densidad de los focos de condensación bilaterales y estabilidad de las opacidades nodulares descritas previamente en segmentos apicoposterior y lingular del LSI. También persisten algunas densidades micronodulares centrolobulillares en el lóbulo inferior izquierdo. Bandas atelectásicas bilaterales, sin cambios. Disminución de derrame pleural derecho, actualmente leve. A izquierda no se observa derrame. No se observa derrame pericárdico. Vasos mediastínicos permeables, sin alteraciones. No se observa adenopatías mediastínicas. Algunos linfonodos hiliares derechos aumentados de tamaño, pero menores que en examen previo. Esqueleto torácico no se observan lesiones óseas traumáticas ni destructivas. Catéter venoso central yugular derecho con extremo distal en vena cava inferior. Catéter venoso yugular izquierdo en extremo distal en tronco venoso braquiocefálico izquierdo. Sonda enteral visualiza parcialmente en cuerpo gástrico. Resto del estudio sin cambios.

Impresión:
Disminución de los focos de condensación y estabilidad de opacidades nodulares descritas previamente. Leve derrame pleural derecho, de menor cuantía. Actualmente no se identifica derrame pleural izquierdo.